TC de tórax
Antecedentes: Limitación crónica al flujo aéreo. Secuelas de TBC. Obs bronquiectasias.
Descripción de hallazgos: Tráquea y bronquios principales permeables. Bronquiectasias cilíndricas, arrosariadas y quísticas bilaterales, agrupadas y en mayor número en el lóbulo inferior izquierdo y el lóbulo superior derecho. En el lóbulo inferior izquierdo se asocian a atelectasia parcial En ambos lóbulos inferiores, língula y segmento posterior del lóbulo superior se observan opacidades en vidrio esmerilado y pequeñas condensaciones peribronquiales, de aspecto inflamatorio. No se identifican nódulos sospechosos. Superficies pleurales sin engrosamientos o derrame. Aorta ascendente levemente dilatada, mide hasta 41 mm. Placas de ateroma calcificadas en la pared aórtica. Arteria pulmonar de calibre normal. Corazón de tamaño normal. No se observan adenopatías hiliares o mediastínicas. Estructura ósea sin lesiones destructivas o infiltrativas.
Impresión: Bronquiectasias bilaterales. Atelectasia parcial cicatricial del lóbulo inferior izquierdo en relación a las bronquiectasias a este nivel. Signos inflamatorios peribronquiales bilaterales. Aterosclerosis aórtica. Leve dilatación de aorta ascendente.